Hallazgos: Vía aérea principal permeable, con algunos fenómenos de impactación mucosa en la tráquea superior. Cánula de traqueostomía aparentemente bien situada. Leve enfisema subcutáneo y mediastínico en relación a esta. No se observa imágenes de condensación. Algunos nódulos pulmonares, el mayor de 3 mm en segmento lingular superior. No se observa derrame pleural. Grandes vasos mediastínicos de trayecto y calibre normales, con algunas placas de ateroma parcialmente calcificadas parietales aórticas. Corazón de tamaño normal. Calcificaciones en arterias coronarias. No se observa linfonodos mediastínicos mayores de 10 mm. Catéter venoso subclavio izquierdo con extremo en vena braquiocefálica izquierda. Sonda enteral con extremo en fondo gástrico.
Impresión: Pequeños nódulos de naturaleza indeterminada. Leve enfisema subcutáneo y mediastínico, probablemente en contexto de procedimiento reciente.